INFORME DE TC DE TÓRAX

HALLAZGOS:
Examen técnicamente adecuado con buena opacificación de la arteria pulmonar y sus ramas. Pequeño defecto lineal no oclusivo del tercio distal de arteria pulmonar derecha que se extiende a rama lobar inferior, compatible con secuela de TEP no reciente. No se observan otros defectos de llene, en especial no hay imagen de trombo agudo. El tronco de la arteria pulmonar mide 28 mm de diámetro. Cámaras cardíacas de tamaño conservado, con relación VD/VI menor a uno. Grandes vasos mediastínicos de trayecto y calibre conservados. Ateromatosis calcificada de las arterias aorta, coronarias e inicio de los vasos supraaórticos. No se observan linfonodos mediastínicos aumentados de tamaño. Árbol tráqueo-bronquial principal permeable. Parénquima pulmonar con leve enfisema centrolobulillar y paraseptal de predominio de lóbulos superiores. La densidad del parenquima es levemente inhomogenea, sugerente de atrapamiento aéreo. Opacidades intersticiales con atenuación en vidrio esmerilado en segmentos antero-laterales de los lóbulos inferiores. En la base pulmonar derecha hay un solevantamiento de la cúpula diafragmática secundario a tejido de densidad adiposa perirrenal derecho. No se observan lesiones traumáticas ni destructivas en el esqueleto torácico.

IMPRESIÓN:
Pequeña secuela de tromboembolismo en la rama derecha de arteria pulmonar, sin imágenes de tromboembolismo actual. Enfisema pulmonar, signos de bronquiolitis respiratoria con fibrosis y alteración de la vía aérea con zonas de atrapamiento aéreo, en espectro de entidades vinculada al hábito tabáquico. Ateromatosis aórtica, arterias coronarias y vasos supraaórticos.